TC de tórax
Hallazgos: Arteria pulmonar de calibre normal, adecuadamente contrastada. No se observan defectos de llene sugerentes de tromboembolismo pulmonar. Aorta permeable, de calibre normal. Corazón de tamaño normal. No se observa linfonodos mediastínicos aumentados de tamaño. Árbol tráqueo-bronquial principal permeable. Pulmones bien insuflados, sin focos de condensación ni masas pulmonares. Pequeño nódulo de 6 mm calcificado en el lóbulo medio derecho. No se observa derrame pleural.
Impresión diagnóstica: Examen negativo para tromboembolismo pulmonar.